Tomografía computada de tórax
Hallazgos: Árbol traqueobronquial principal permeable. No se observan focos de condensación ni nódulos sospechosos. Bandas parenquimatosas con material de sutura en LSD y LID. Superficies pleurales y pericardio sin alteraciones. Corazón de tamaño normal. Grandes vasos mediastínicos de trayecto y calibre normales. Placas de ateroma calcificadas aórticas. No se observan linfonodos mediastínicos aumentados de tamaño. Esqueleto torácico sin lesiones infiltrativas evidentes. Fractura en consolidación del arco lateral de la novena costilla derecha.
Impresión: Cicatrices parenquimatosas del LSD y LID . No se demostró evidencia morfológica de enfermedad pulmonar difusa. Ateromatosis aórtica calcificada. Fractura costal derecha.